Hallazgos: Artefacto de movimiento que dificulta la correcta evaluación vascular. Aorta torácica de calibre y trayecto conservados en todos sus segmentos, con placas mixtas en el arco aórtico, marginales. Placa irregular que disminuye en un 25 a 30% el lumen de la aorta en su segmento descendente torácica, con extensión hacia aorta abdominal caudal a la emergencia del tronco celíaco. Tronco de la arteria pulmonar de 27 mm de diámetro. Corazón de tamaño normal. Calcificaciones en la válvula aórtica. Linfonodos mediastínicos de tamaño normal. Superficies pleurales y pericardio sin alteraciones. Árbol traqueo-bronquial principal permeable. Pulmones adecuadamente insuflados, sin imágenes de condensación ni nódulos mayores a 3mm. Atelectasias bibasales. Lesión osteolitica en la cabeza del húmero derecho con componente de partes blandas, con erosón de la cortical y compromiso articular de 20mm. Cambios degenerativos poliarticulares, caracterizados por disminución severa del espacio y osteofitos. Incidentalmente, en cortes de abdomen superior, se dinetifica un nódulo hipervascular intraluminal en la primera porción del duodeno de 11mm de diámetro.
Impresión: Ateromatosis aórtica, sin estenosis significativa. Lesión hipervascular en el duodeno, que puede corresponder como primera posibilidad a GIST. Se sugeire evaluar dirigidamente. Lesión lítica del húmero derecho.